Descripción de hallazgos: Aorta torácica de calibre y trayecto conservados en todos sus segmentos. Leve dilatación y trayecto tortuoso de las arterias bronquiales. No se identifican signos de sangrado activo. El tronco de arteria pulmonar mide 21 mm, presenta adecuada opacificación de sus ramas, sin defectos de llene sugerentes de trombos. Corazón de tamaño normal, sin derrame pericárdico. Adenopatía subcarinal de 11 mm. Árbol traqueo-bronquial principal permeable. Bronquiectasias por tracción en ambos lóbulos superiores, de aspecto secuelar. Pulmones adecuadamente insuflados, sin imágenes de condensación. Se mantienen las secuelas parenquimatosas en ambos lóbulos superiores. Nódulos calcificados en el pulmón izquierdo, el mayor de aproximadamente 12 mm en el segmento ápicoposterior del lóbulo superior, sin cambios respecto al estudio del 2007. El pequeño nódulo sólido subpleurale del segmento superior del lóbulo inferior izquierdo, ha aumentado de tamaño, actualmente mide 6 mm. Leve neumotórax izquierdo. No se observa derrame pleural. Esqueleto torácico sin lesiones de aspecto agresivo. Nódulo mamario izquierdo. Dilatación de la vía biliar extrahepática, en hasta 12 mm.
Impresión: Leve dilatación de las arterias bronquiales, sin signos evidentes de sangrado activo. Leve neumotórax izquierdo. Cambios secuelares en ambos pulmones, sin variación significativa. Nódulo sólido en el segmento superior del lóbulo inferior izquierdo. Nódulos pulmonares calcificados, no sospechosos.